Descripción de hallazgos: Se obtiene contraste adecuado de arteria pulmonar y sus ramas. En rama segmentaria basal posterior del lobulo inferior izquierdo se observa pequeña defecto de llene sospechoso de trombo. Cámaras cardíacas de tamaño normal. Relación ventrículo derecho - ventrículo izquierdo menor a 1. Focos de condensación en ambos lóbulos inferiores asociado a algunas áreas de atenuación en vidrio esmerilado y pequeñas densidades centro lobulillares en árbol en brote. Derrame pleural bilateral de leve a moderada cuantía. Arbol tráqueo bronquial principal permeable. Línea venosa central con su extremo distal en vena cava superior.
Impresión: Imagen sospechosa de tromboembolismo segmentario Foco de condensación en ambos lóbulos inferiores con características sugerentes de neumonía.